Hallazgos: Masa pleural de contornos irregulares y densidad heterogénea basal y medial a derecha, conocida, que se acompaña de moderado a extenso derrame pleural loculado, con realce de las hojas pleurales. El derrame presenta más lóculos que en el examen previo y se observa algunas imágenes espontáneamente hiperdensas en su porción declive de aspecto hemático. No se identifica signos de sangrado activo. Se ha instalado drenaje multipropósito posterobasal en el espacio pleural derecho. La masa pleural se extiende al mediastino, determinando compresión de la vena pulmonar inferior derecha, de la vena cava inferior, de la desembocadura del seno coronario, la aurícula izquierda y del esófago distal, sin poder determinar invasión por este método. No se observa derrame ni nódulos pleurales a izquierda. Grandes vasos mediastínicos permeables. No se observa trombos en las ramas principales de la arteria pulmonar. Corazón sin cambios. No se observa derrame pericárdico. No se observa adenopatías mediastínicas. Pequeños linfonodos paracardíacos derechos de hasta 5 mm. Reservorio quimioterapia en región pectoral derecha, con extremo distal de catéter en vena cava superior. Vía aérea principal permeable. Atelectasia completa del lóbulo inferior derecho y de parte del lóbulo medio del lóbulo superior derecho secundaria al derrame. Engrosamiento septal liso pulmonar bilateral leve. Bandas atelectásicas bilaterales. Clips quirúrgicos en el pulmón derecho. No se observa nódulos de carácter sospechoso. Esqueleto torácico sin lesiones infiltrativas.
Impresión diagnóstica: Masa pleural basal derecha neoplásica, según lo descrito asociada a moderado - extenso derrame pleural loculado, con caracteres de exudado y escaso contenido hemático. Sin signos de sangrado activo. Leves signos de edema pulmonar.